TC de tórax
Hallazgos: Arbol traqueo-bronquial principal permeable. No se observan imágenes de condensación ni nódulos pulmonares. Cicatriz parenquimatosa en el LSD. Banda atelectásica en relación al lóbulo inferior izquierdo. Cavidad pleural y pericardio sin alteraciones. En relación a los vasos supraaórticos en especial, carótida común derecha e izquierda y tronco braquiocefálico derecho se identifica engrosamiento concéntrico parietal difuso, que no determina estenosis significativa, el cual aumenta su coeficiente de atenuación en las adquisiciones contrastadas tardías. En la aorta descendente se identifica marcada disminución de calibre, asociado a la presencia de engrosamiento parietal difuso de similares características a las descritas a los vasos supraaórticos determinando una disminución marcada de calibre a nivel del hiato, con un diámetro anteroposterior a este nivel de 4 mm. El tronco de la arteria pulmonar, mide aproximadamente 22 mm y la aorta ascendente en su porción tubular mide 24 mm, ambos de difícil caracterización por artefacto de movimiento. No se identifican linfonodos aumentados de tamaño. Timo prominente, esperable para la edad de la paciente.
Impresión: Signos tomográficos de vasculitis, que dada la edad de la paciente y distribución, es compatible con una enfermedad de Takayasu. Estenosis de aorta descendente.